TC DE TÓRAX

HALLAZGOS:
Vía aérea principal permeable. No se observa focos de condensación ni nódulos pulmonares mayores de 4 mm. Atelectasias bibasales y opacidades en vidrio esmerilado bilaterales que impresionan de origen hipoventilatorio. Derrame pleural laminar derecho. Grandes vasos mediastínicos permeables y de calibre conservado. Corazón de tamaño normal. No se observa derrame pericárdico. Linfonodos en cadena mamaria interna derecha de hasta 6,5 mm en el eje menor. No se observa adenopatías hiliares ni axilares. Pequeños linfonodos infratiroideos izquierdos, inespecíficos. Expansor mamario derecho con reservorio subcutáneo en pared torácica lateral inferior derecha, este último asociado a leve cantidad de líquido y aumento de la densidad del tejido adiposo adyacente. Linfonodos retroperitoneales izquierdos de hasta 9 mm de eje menor. Esqueleto torácico sin lesiones infiltrativas.

IMPRESIÓN:
Adenopatías en cadena mamaria interna derecha. Derrame pleural laminar derecho.